Informe de TC de tórax

Descripción de hallazgos:
Árbol tráqueo-bronquial principal permeable, identificándose algunos divertículos traqueo bronquiales, sin significado patológico. No se observan imágenes de condensación. Tenues focos de bronquiolitis en lóbulo inferior izquierdo. No se observa derrame pleural. Corazón de tamaño normal. Pericardio sin alteraciones. Grandes vasos mediastínicos de trayecto y calibre conservado. No se observan linfonodos mediastínicos aumentados de tamaño. Esqueleto torácico sin evidencia de lesiones óseas traumáticas ni destructivas. Nódulos tiroideos bilaterales, los cuales se puede caracterizar de mejor manera con ultrasonido. Pequeña hernia diafragmática posterior derecha, tipo Bochdaleck, con contenido adiposo.

Impresión:
Sin evidencia de diseminación torácica. Foco de bronquiolitis del lóbulo inferior izquierdo. Nódulos tiroideos.